TC de tórax
Descripción de hallazgos: Derrame pleural masivo derecho, asociado a atelectasia pasiva del pulmón ipsilateral. Se observa discreto engrosamiento y realce de la pleural parietal, inespecifico. Desplazamiento de estructuras mediastínicas hacia contralateral Derrame pleural izquierdo de leve a moderada cuantia. Pulmón izquierdo disminuido de volumen por la desviación del mediastino, sin imágenes de condensación ni nódulos Grandes vasos mediastínicos de calibre normal. No se observa linfonodos mediastínicos aumentados de tamaño. Corazón de tamaño normal. Ascitis.
Impresión: Derrame pleural bilateral, masivo a derecha. Discreto engrosamiento pleural inespecifico